TC de tórax
Hallazgos: Se observa un patrón pulmonar difuso con aspecto de relleno alveolar, asociado a algunas áreas de retículo intralobulillar que sugiere compromiso intersticial. En las zonas de mayor compromiso se observa discreta dilatación y distorsión de estructuras bronquiales, lo que puede indicar algún grado de organización aunque no necesariamente irreversibilidad. No se observa imágenes de panal. No se observa enfisema. El árbol bronquial se observa permeable. En mediastino se observa algunos linfonodos paratraqueales - subcarinales calcificados y no calcificados. Cámaras cardiacas de tamaño normal. No se observa derrame pleural. No se observa derrame pericárdico.
Impresión: Enfermedad pulmonar difusa con patrón de relleno alveolar predominante, sin atributos de especificidad.